TC de tórax

Antecedentes:
Fiebre de foco desconocido. Enfermedad renal crónica en hemodiálisis. Catéter de peritoneodiálisis disfuncional.

Descripción de hallazgos:
Vía aérea central principal permeable. Movimiento respiratorio e hipoinsuflación que limitan el estudio. En este contexto, no se identifican focos de condensación ni nódulos pulmonares mayores de 6 mm. Engrosamiento septal y del intersticio peribroncovascular bilateral, mayor hacia las bases pulmonares, que puede ser origen congestivo. Opacidades reticulares bilaterales, en lóbulos superiores de distribución predominante subpleural y en bases aparentemente peribroncovasculares, asociado a dilatación bronquial. Bronquiectasias en base derecha, adyacentes a la cúpula diafragmática. Enfisema centroacinar. Corazón aumentado de tamaño, con signos de crecimiento de cavidades izquierdas. Extensas calcificaciones en el plano del anillo mitral y de vasos coronarios. ¿Stent en DA?. También se aprecian algunas calcificaciones en el plano valvular aórtico. Leve derrame pleural bilateral sin signos de loculación, con atelectasias subsegmentarias en ambas bases pulmonares. Pericardio fino, sin derrame. Aorta torácica de calibre conservado, con placas ateromatosas calcificadas mayores en el arco y segmento descendente. Troncos vasculares supraaórticos de configuración habitual, también muestran placas ateromatosas calcificadas. Tronco de la arteria pulmonar dilatado, mide hasta 37 mm. Algunas adenopatías hiliares y paratraqueales inferiores derechas de hasta 13 mm, inespecíficas. Esqueleto torácico sin lesiones agresivas. Secuelas de fracturas de arcos costales derechos. Fractura y aplastamiento de cuerpos vertebrales lumbares y dorsales altos. Catéter venoso derecho, con extremo distal en vena cava superior.

Impresión:
Signos de congestión pulmonar. Cardiomegalia, con dilatación de cavidades izquierdas y marcada calcificación del anillo mitral. Leve derrame pleural bilateral. Ateromatosis aortocoronaria y de vasos supraaórticos. Dilatación del tronco de la arteria pulmonar. Hallazgos sugerentes de enfermedad pulmonar intersticial, que eventualmente puede caracterizarse una vez resuelto el cuadro agudo. Secuelas de fracturas de arcos costales derechos y cuerpos vertebrales.